Informe de TC de tórax

Antecedentes:
Recambio de aorta ascendente. Válvula aórtica protésica. Obs Sangramiento mediastínico.

Hallazgos:
Prótesis valvular aórtica que determina importantes artefactos lineales, sin embargo no se observan hallazgos que sugieran la presencia de colecciones o pseudoaneurisma a este nivel. Aorta protésica de calibre conservado y permeable. Leve cantidad de líquido y aire rodeando el sitio quirúrgico, con densidad de hasta 40 UH sin captación periférica del medio de contraste. En la región retroesternal se observa una colección alargada, densa, de hasta 70 UH, de aspecto hemático que se relaciona con un tubo de drenaje a este nivel. Su volumen no es mayor de 50 ml. No hay evidencias de un sangramiento activo. Corazón de tamaño normal. Leve cantidad de líquido pericárdico. Neumomediastino hacía anterior, postquirúrgico. Otro tubo de drenaje mediastínico levemente lateralizada a derecha y tubo de drenaje pleural en el lado izquierdo, este último en el ápice del hemitórax. Vía venosa en vena cava superior Tráquea y bronquios permeables. Leve derrame pleural bilateral con densidad líquido. Atelectasia en ambos lóbulos inferiores hacia posterior y en relación con el derrame pleural. Suturas metálicas esternales. Leve cantidad de gas en las partes blandas de la pared torácica anterior. No se observan colecciones a este nivel.

Impresión:
Cambios postquirúrgicos en el mediastino y la pared torácica. No se observan signos de sangrado activo. Pequeña colección de aspecto hemático retroesternal